Tomografía computada de tórax
Hallazgos: Árbol traqueo-bronquial principal permeable. No se observa imágenes de condensación ni nódulos pulmonares sospechosos. Superficies pleurales y pericardio sin alteraciones. Corazón de tamaño normal. Grandes vasos mediastínicos de calibre conservado. No se observa adenopatías mediastínicas, hiliares ni axilares. Esqueleto torácico sin lesiones de aspecto agresivo. Calcificación puntiforme mamaria izquierda.
Impresión: Examen sin hallazgos patológicos.